Antecedentes: Cáncer de próstata. No se cuenta con exámenes previos.
Descripción de hallazgos: Vía aérea principal permeable, con algunas secreciones en el lumen de la tráquea. No se observa focos de condensación. Cuatro nódulos pulmonares en el segmento lateral del LM, el mayor de 10 mm (imágenes 98, 102, 109 y 112). Pequeño nódulo de 2 mm en el segmento superior del LII (imagen 73). No se observa derrame pleural. Grandes vasos mediastínicos permeables de calibre conservado. Placas de ateroma parietales mixtas en el origen del tronco de arterial braquiocefálico y aórticas, algunas de superficie irregular en la aorta descendente. Corazón de tamaño normal. Calcificaciones coronarias. Linfonodos mediastínicos menores de 10 mm. Área esclerótica de 11 mm en el cuerpo vertebral dorsal T9, inespecífica. Masa sólida heterogénea de contornos lobulados en relación a la cabeza pancreática, de aproximadamente a 8,1 x 9,6 cm, asociada a moderada dilatación del conducto de Wirsung y atrofia del parénquima distal. La vena porta principal se encuentra permeable, así como la cava inferior, que presenta compresión por la masa antes descrita a nivel de la confluencia de la vena renal izquierda. Imagen quística cortical renal derecha de 29 mm.
Impresión: Nódulos pulmonares bilaterales de naturaleza indeterminada. Ateromatosis aortocoronaria y de troncos supraaórticos. Masa sólida en cabeza pancreática de aspecto neoplásico. Quiste renal derecho. Foco de esclerosis en cuerpo vertebral T9, que puede corresponder a foco de enostosis o a implante secundario.